INFORME DE TC DE TÓRAX

HALLAZGOS:
Las medidas de la aorta son las siguientes: SEGMENTO Medida (mm) Anillo valvular 29 Porción sinusal 42 Unión sinotubular 34 Aorta ascendente proximal 35 Aorta ascendente distal 34 Cayado aórtico 31 Istmo 32 Aorta descendente 29 Troncos supraaórticos sin anormalidad. Árbol tráqueo-bronquial principal permeable. Pulmones bien insuflados, sin sombras de condensación ni nódulos. Imágenes lineales confluentes, de 6 mm, en la periferia del segmento posterior del lóbulo superior derecho, que no muestra variaciones respecto de exámenes previos. Superficies pleurales sin alteración Linfonodos mediastínicos normales Corazón de tamaño normal. Algunas calcificaciones de arterias coronarias. Grandes vasos mediastínicos de trayecto y calibre normal. Foco de enostosis de 6 mm en el aspecto lateral del séptimo arco costal derecho, sin variaciones.

IMPRESIÓN:
Pequeño foco de aspecto cicatricial en el LSD.